TOMOGRAFÍA COMPUTADA DE TÓRAX
HALLAZGOS: Tráquea y bronquios fuentes permeables. Tubo endotraqueal con extremo aproximadamente a 37 mm de la carina. Secreciones endoluminales en la periferia del bronquio fuente izquierdo y en los bronquios para los segmentos basales del lóbulo inferior izquierdo, en estos últimos condicionando obstrucción parcial. Algunas bronquiectasias en el lóbulo inferior derecho. Respecto a estudio previo, han disminuido significativamente de tamaño los focos de relleno alveolar del lóbulo superior derecho. Atelectasia parcial de los lóbulos inferiores. Leve derrame pleura bilateral de discreta mayor cuantía que examen previo. Grandes vasos mediastínicos de trayecto y calibre conservados, con placas de ateroma parietales aórticas calcificadas. Corazón de tamaño normal. Linfonodos mediastínicos subcarinales de hasta 11 mm. Linfonodos gastrohepáticos y retroperitoneales levemente aumentados de tamaño. Pequeños nódulos hipodensos tiroideos bilaterales. Hipercifosis de la columna dorsal, con acuñamiento anterior de cuerpos vertebrales dorsales medios. Alteración difusa de la densidad del esqueleto torácico con imágenes de menor densidad en cuerpos vertebrales y esternón . Sonda enteral con extremo infradiafragmático.
IMPRESIÓN DIAGNÓSTICA: Regresión parcial del focos de condensación del lóbulo superior derecho. Condensación y atelectasia parcial de los lóbulos inferiores, en el izquierdo asociada a signos de ocupación bronquial por secreciones. Leve derrame pleural bilateral de discreta mayor cuantía que examen previo. Ateromatosis cálcica aórtica. Linfonodos abdominales aumentados de tamaño